Informe de TC de tórax

Hallazgos:
Adecuado contraste de la arteria pulmonar y las ramas principales. No se observa defectos de llene sugerentes de trombos. El tronco de la arteria pulmonar pulmonar mide 31 mm. Corazón de tamaño conservado, con una relación VD - VI menor a 1. Extensas calcificaciones en arterias coronarias y signos de revascularización miocárdica. Aorta de calibre normal, con placas de ateromas parcialmente calcificadas parietales. Linfonodos mediastínicos menores de 10 mm. Pequeña hernia hiatal por deslizamiento. Vía aérea principal permeable. Condensación y atelectasia parcial del lóbulo inferior izquierdo. Focos de relleno alveolar y opacidades en vidrio esmerilado pulmonares bilaterales de distribución peribroncovascular de predominio central, mayores en los lóbulos superiores y lóbulo medio. Moderado derrame pleural bilateral, mayor a derecha, con densidad de líquido y un suave contorno convexo a derecha. Leve a moderada cantidad de líquido libre peritoneal perihepático y periesplénico. Alambres de cerclaje esternal continuos.

Impresión:
Examen sin evidencias de tromboembolía pulmonar. Compromiso alveolar bilateral compatible con neumonia multifocal. Derrame pleural bilateral moderado, con algunos signos de loculación a derecha. Leve a moderada ascitis. Ateromatosis cálcica aortocoronaria.